Hallazgos: Árbol traqueobronquial principal permeable. Nódulo sólido poligonal de 3 mm en el segmento anterior del lóbulo superior derecho (imagen 153), impresiona linfonodo intrapulmonar. Nódulo sólido de 2 mm en el segmento apicoposterior del lóbulo superior izquierdo (imagen 156). Nódulo sólido de 3 mm en el segmento medial del lóbulo medio (imagen 236). Todos estos nódulos sin cambios al comparar con estudio anterior. Parénquima pulmonar sin imágenes de condensación. Superficies pleurales y pericardio sin alteraciones. Corazón de tamaño normal. Grandes vasos mediastínicos de trayecto y calibre normales. No se observa linfonodos mediastínicos aumentados de tamaño. Esófago levemente dilatado con contenido líquido. Hernia Bochdalek de bilateral. Sindesmofitos de los cuerpos vertebrales dorsales medios. Múltiples lesiones óseas de predominio esclerótico en las estructuras óseas evaluadas, sin variaciones significativas. Lesión nodular de la mama derecha y adenopatías axilares sin cambios.
Impresión: Pequeños nódulos pulmonares inespecíficos, sin variaciones. Lesión nodular en mama derecha y adenopatías axilares sin cambios. Lesiones escleróticas óseas compatibles con metástasis, también sin variaciones